DESCRIPCIÓN DE HALLAZGOS: Árbol traqueo-bronquial principal permeable. Pared bronquial engrosada. Bronquiolectasias aisladas por tracción bilaterales. Pulmones sin imágenes de condensación. Nódulos de 4 mm (imágenes 147 y 182) en segmentos basales lateral y anterior del lóbulo inferior derecho. Enfisema paraseptal escaso en segmento superior del lóbulo inferior derecho y en ápices. Superficies pleurales y pericardio sin alteraciones. Corazón de tamaño aumentado, con crecimiento de la aurícula izquierda. Calcificación en válvula aórtica y anillo mitral. Arteria pulmonar mide 33 mm de diámetro, resto de vasos mediastínicos de trayecto y calibre normales. Calcificaciones aórticas y en vasos supraaórticos. Linfonodos mediastínicos aumentados de tamaño hasta 19 mm a nivel paratraqueal inferior derecho. Esqueleto torácico sin lesiones traumáticas ni infiltrativas evidentes. Espondilosis dorsal, osteofitos prominentes a derecha.
IMPRESIÓN DIAGNÓSTICA: Pequeños nódulos pulmonares derechos de naturaleza indeterminada. Enfisema pulmonar leve. Adenopatías mediastínicas. Arteria pulmonar dilatada, sugerente de hipertensión pulmonar. Cardiomegalia. Ateromatosis calcificada aórtica y de vasos supraaórticos.